TC de tórax

Hallazgos:
Aorta torácica trayecto y calibre normal. Arteria pulmonar de calibre conservado, mide 25 mm. En el territorio vascular pulmonar no se observan defectos de llene que sugieran trombos. Retornos venosos pulmonares y sistémicos normales. Corazón de tamaño normal. La relación VD - VI es menor de 1. No observo hallazgos sugerentes de shunt arteriovenoso. No se observan adenopatía hiliares o mediastínicas. Tráquea y bronquios permeables. Parénquima pulmonar sin focos de condensación ni nódulos mayores de 4 mm. No se observa derrame pleural. Estructura ósea sin lesiones destructivas o infiltrativas.

Impresión:
Examen sin hallazgos sugerentes de tromboembolismo pulmonar